TOMOGRAFÍA COMPUTADA DE TÓRAX
HALLAZGOS: Tráquea y bronquios permeables. Engrosamiento difuso de la vía aérea, con presencia de bronquiectasias quísticas en língula y cilíndricas en LM, con impactaciones mucosas distales. Patrón en mosaico con disminución de los vasos, especialmente en língula y LM. Moderado a severo enfisema pulmonar centro - lobulillar y paraseptal que compromete en mayor medida a los lóbulos superiores y segmentos superiores de los lóbulos inferiores. Opacidades centrolobulillares mal definidas, algunas de ellas con morrfología en árbol en brote en el segmento superior del lóbulo inferior derecho. Opacidades pleuropulmonares de aspecto cicatricial en ambas regiones apicales. Opacidad nodular de 12 mm en el segmento superior del lóbulo inferior izquierdo (imagen 49). No se observa derrame pleural. Corazón de tamaño normal. Pericardio sin alteraciones. Grandes vasos mediastínicos de calibre y trayecto normales. Ateromatosis aórtica y coronaria. No se observan adenopatías mediastínicas aumentadas de tamaño. Quistes tiroideos derechos y nódulo tiroideo parcialmente calcificado a izquierda. Esqueleto torácico sin evidencias de lesiones traumáticas ni destructivas.
IMPRESIÓN: Enfisema pulmonar. Bronquiectasias bilaterales y signos de bronquiolitis constrictiva. Las imágenes descritas en lóbulo inferior izquierdo son sugerentes de bronquiolitis infecciosa. Nódulo pulmonar en lóbulo inferior izquierdo de naturaleza indeterminado. Ateromatosis aórtica y coronaria.